TC de tórax
Hallazgos: Examen técnicamente adecuado, con buen opacificación de la arteria pulmonar y sus ramas. No se observan defectos de llene en el árbol arterial pulmonar, compatible con trombos. El tronco de la arteria pulmonar mide 31 mm. Corazón aumentado de tamaño, con dilatación de las cuatro cámaras. Pericardio sin alteraciones. Resto de grandes vasos mediastinicos sin alteraciones. Moderado derrame pleural derecho. No se identifican linfonodos mediastínicos aumentados de tamaño. Tráquea y bronquios principales permeables. No se identifican condensaciones ni nódulos. Atelectasia parcial del lóbulo inferior derecho, probablemente pasiva. Se observa reflujo del contraste hacia la vena cava inferior y venas hepáticas. Leve cantidad de líquido libre peritoneal
Impresión diagnóstica: Examen sin evidencias de tromboembolismo pulmonar. Moderado derrame pleural derecho. Cardiomegalia, con dilatación de las cuatro cámaras. Dilatación del tronco de la arteria pulmonar, sugerente de hipertensión pulmonar. Leve cantidad de líquido libre peritoneal